Hallazgos: Examen con adecuada opacificación del tronco de la arteria pulmonar y sus ramas, sin identificarse defectos de llene compatibles con trombos. Grandes vasos mediastínicos de calibre normal. El tronco de la arteria pulmonar mide 29 mm. Corazón de tamaño normal, con relación VD/VI menor a 1. No se observa derrame pericárdico. Ateromatosis coronaria. No se observan adenopatías. No se identifican lesiones óseas de aspecto agresivo. Derrame pleural izquierdo laminar. Vía aérea principal permeable. Mayor extensión y densidad de las opacidades pulmonares bilaterales en todos los lóbulos, excepto en el inferior derecho en el que han disminuido de tamaño y aumentado de densidad. Esófago de calibre normal. Pequeña hernia hiatal. Hígado de forma normal, con discreta hipertrofia del caudado, sin cambios. Clips en el lecho vesicular.
Impresión diagnóstica: Examen sin evidencia de tromboembolismo pulmonar. Mayor extensión y densidad de las opacidades pulmonares bilaterales.